TOMOGRAFÍA COMPUTADA DE TÓRAX

HALLAZGOS:
Tráquea y bronquios principales permeables. No se observan focos de condensación. Nódulo sólido de 4 mm localizado en el segmento basal anterior del lóbulo inferior izquierdo (Imagen 219). No se observa derrame pleural ni pericárdico. Corazón de tamaño normal. Grandes vasos mediastínicos de calibre conservado. no se observan adenopatías mediastínicas ni hiliares. Linfonodos axilares bilaterales prominentes (hasta 18 mm), pero con morfología conservada. No se observan lesiones óseas traumáticas ni infiltrativas.

IMPRESIÓN:
Examen sin hallazgos significativos.